TC de tórax

Descripción de hallazgos:
Vía venosa central ingresando por la vena subclavia derecha y con su extremo distal en la vena cava superior. Sonda enteral cursando por el interior de la prótesis esofágica y con su extremo distal infradiafragmatico. Se aprecia contenido líquido en el interior de la prótesis esofagica, la cual impresiona sin cambios. Traqueostomia bien situada, con abundantes secreciones en la via aerea proximal, canula con su extremo distal a aproximadamente 1 cm de la carina. En el presenta control persisten los dos tubos de drenaje pleural derechos, con sus extremos distales en similares ubicaciones y a izquierda se aprecia retiro del catéter tipo pig-tail e instalación de un tubo pleural con su extremo distal en el tercio medio posterior de la cavidad pleural y dos tubos de drenaje con sus extremos distales en situación retroesofagica. Persiste atelectasia de ambos lóbulos inferiores, mayor a izquierda, con obstrucción por compresión extrínseca de tejido de partes blandas sobre el bronquio para el LII. El bronquio para el lóbulo inferior derecho esta permeable. Se observa persistencia del derrame pleural derecho, de similar magnitud que en examen previo, asociado a realce pleural y burbujas de gas de distribución no gravitatorio dependiente en su interior, lo que plantea la posibilidad de existencia de múltiples tabiques o liquido espeso en su interior. A izquierda se observa leve aumento del derrame pleural loculado, actualmente presenta contenido denso en la porción declive, sugerente de contenido hematico, asociado a burbujas de gas difusas en su interior. Ha aparecido una nueva loculación pleural en el aspecto apico-lateral de esta. En el presenta control no se logra identificar claramente la colección mediastinica. Grandes vasos y corazón sin variaciones significativas, persistiendo trombo periférico en la vena yugular interna izquierda. Linfonodos mediastínicos aumentados de tamaño, sin cambios. Leve aumento de la densidad del tejido celular subcutaneo en forma difusa, asociado a burbujas de gas en relación a la entrada de los tubos pleurales a izquierda. Resto del examen si n cambios significativos

Impresión:
Atelectasia de ambos lóbulos inferiores, con obstrucción del bronquio para el LII. Leve aumento del derrame pleural a izquierda, sin lograra identificarse la colección mediastinica descrita en exámenes previos. Nuevo derrame pleural loculado apical izquierdo.